Antecedentes clínicos de CA de testículo operado en control. Se dispone de tomografías computadas previas para comparar desde el 2017. Hallazgos. Tráquea y bronquios de calibre normal, permeable. Persisten nódulos de 2 mm en lóbulo superior izquierdo, lóbulo inferior izquierdo y lóbulo inferior derecho, sin variación respecto de controles previos. No se han agregado nuevas lesiones nodulares pulmonares ni áreas de condensación. No se ha agregado derrame pleural. Corazón de tamaño normal. Arteria pulmonar de 29 mm, sin cambios. Aorta de calibre y trayecto normales. Tronco vasculares de latido calibres conservados. Catéter venoso yugular derecho con extremo distal en vena cava superior. No se han agregado adenopatías en mediastino No hay evidencia lesiones óseas destructivas.

Impresión diagnóstica:
Pequeños nódulos pulmonares bilaterales, estables desde 2017, presuntamente benignos. No hay variaciones respecto de controles previos.